TC de tórax
Hallazgos: Examen técnicamente adecuado, con buena opacificación de la arteria pulmonar y sus ramas. No se observan defectos de llene en el árbol arterial pulmonar compatibles con trombos. Tronco de la arteria pulmonar de 30 mm de diámetro. Cámaras cardiacas de tamaño conservado, con relación VD/VI < 1. Calcificación de la válvula aórtica sin cambios. Grandes vasos mediastínicos de calibre normal. Origen común del tronco arterial braquiocefálico y de la arteria subclavia izquierda como variante de la normalidad. Ateromatosis aortocoronaria y de los vasos supraaórticos sin variación. Superficies pleurales y pericardio sin alteraciones. Árbol traqueo-bronquial principal permeable. Traqueostomizado con escasas secreciones traqueo-bronquiales sin cambios. Estabilidad en el enfisema pulmonar centrolobulillar moderado y paraseptal sustancial bilateral. También en los signos de fibrosis caracterizados por panalización de predominio basal asociado a bronquiectasias y bronquiolectasias por tracción. Persisten las áreas en vidrio esmerilado difusas, de mayor densidad en el lóbulo medio y lóbulo superior derecho, que impresionan de mayor densidad que en estudio previo, y similar distribuciòn. Espondilosis cérvico-dorso-lumbar, con aplastamiento de los cuerpos vertebrales C5-C6 sin variación. Divertículos colónicos sin signos de complicación., no complicados.
Impresión: Examen sin evidencias de tromboembolismo pulmonar. Enfermedad pulmonar difusa fibrótica con signos de exacerbación caracterizados por vidrio esmerilado difuso, de mayor densidad en el lóbulo medio y LSD, que pudiese estar en el contexto inflamatorio - Infeccioso, con patrón inespecífico para COVID 19. Enfisema pulmonar centrolobulillar y paraseptal sin cambios. Resto del estudio sin variación significativa.